TC de tórax

Hallazgos:
Vía aérea principal permeable. Cambios de aspecto postquirúrgico cervicales inferiores, con traqueostomía con cánula con extremo a aproximadamente 7 cm de la carina. Engrosamiento parietal concéntrico de la tráquea, inespecífico. No se observa focos de condensación ni nódulos pulmonares sospechosos. Atelectasias subsegmentarias bibasales. Pequeños nódulos calcificados de 2 y 4 mm en el segmento apical del lóbulo superior derecho, benignos, sin cambios. Leve enfisema pulmonar centrolobulillar y paraseptal, sin cambios. No se observa derrame pleural. Grandes vasos mediastínicos de trayecto y calibre conservados. Escasas placas de ateroma hipodensas en el arco aórtico. Corazón de tamaño normal. Linfonodos mediastínicos e hiliares derechos de hasta 9 mm, sin cambios significativos. Esqueleto óseo torácico sin lesiones destructivas. Foco de esclerosis en la tercera costilla izquierda, también sin cambios.

Impresión diagnóstica:
Leve enfisema pulmonar. Resto del estudio sin variaciones significativas.